Tomografía computada de tórax

Antecedentes:
Ensanchamiento mediastínico. Neumonía viral.

Hallazgos:
Tráquea y bronquios permeables, de calibre conservado. Condensación y atelectasia en los segmentos superior, basal lateral y basal posterior del lóbulo inferior derecho, con broncograma aéreo. Con uso de contraste endovenoso no se observan signos sugerentes de necrosis. Leve derrame pleural derecho sin signos de tabicación. Escasas opacidades atelectásicas basales posteriores izquierdas y derrame pleural marginal. No se observan nódulos sospechosos. Engrosamiento nodular adiposo del hemitórax derecho que mide 41 x 11 cm. Aorta torácica y arteria pulmonar de calibre conservado. Corazón de tamaño normal. Linfonodos mediastínicos de hasta 12 mm de diámetro. El ensanchamiento mediastínico visible para la vía impresiona estar dado por aumento de volumen tiroideo y elongación de vasos supraaórticos. Vía venosa con extremo insinuado en vena cava superior. Hernia hiatal por deslizamiento. No se observan lesiones óseas destructivas o infiltrativas.

Impresión diagnóstica:
Condensación y atelectasia en el lóbulo inferior derecho. Derrame pleural derecho leve y marginal izquierdo. Elongación de troncos supraaórticos y bocio. Pequeño lipoma pleural derecho. Hernia hiatal por deslizamiento.